TC DE TÓRAX
HALLAZGOS: Árbol traqueo-bronquial principal permeables. Atelectasias subsegmentarias bibasales. Mínimas opacidades centrolobulillares en lóbulos superiores. No se observa imágenes de condensación ni nódulos pulmonares mayores a 5 mm. No se observa derrame pleural ni pericárdico. Corazón de tamaño normal. Grandes vasos mediastínicos de trayecto y calibre conservados. No se observan linfonodos mediastínicos aumentados de tamaño. Esqueleto torácico sin evidencia lesiones óseas traumáticas ni destructivas. HALLAZGOS: Mínimos signos de bronquiolitis respiratoria.